TOMOGRAFÍA COMPUTADA DE TÓRAX
HALLAZGOS: Tráquea y bronquios permeables, de calibre conservado. Signos de enfermedad pulmonar difusa con opacidades reticulares intralobulillares periféricas asociadas a bronquiectasias por tracción con mayor compromiso en las bases. Persiste el extenso compromiso en vidrio esmerilado difuso, el cual ha disminuido en ambas regiones apicales. Han aparecido en este nuevo control escasos focos de relleno alveolar peribroncovasculares en lóbulo inferior izquierdo y parte del segmento apicoposterior del LSI. No se observa derrame pleural. Adenopatias hiliares y mediastínicos levemente aumentados de tamaño, hasta 12 mm, sin cambios significativos. Grandes vasos del mediastino de trayecto y calibre normal. Placa ateromatosa calcificada aórtica. Corazón de tamaño normal. Pericardio sin alteraciones.
IMPRESIÓN: Signos de enfermedad pulmonar difusa con elementos de fibrosis. Compromiso difuso en vidrio esmerilado que ha disminuido levemente en ambos ápices. Focos de condensación periboncovasculares en lóbulo inferior izquierdo de probable etiología inflamatoria. Pudiese estar en el contexto de algún grado de organización.